Informe de TC de tórax
Hallazgos: Aorta torácica de calibre y trayecto normales. Mide hasta 35 mm en su segmento mayor. Presenta algunas placas parietales calcificadas en la aorta ascendente y arco aórtico. Placas ateromatosas mixtas parietales en aorta descendente que determina estenosis menor al 30 %. No se identifican flaps de diseccion, hematomas ni trombos. Vasos supraaórticos de calibre y trayecto normales, con algunas placas parietales calcificadas. El tronco de la arteria pulmonar mide 28 mm de diámetro. No se identifican trombos en el territorio vascular arterial pulmonar evaluable. Pericardio sin alteraciones. Corazón de tamaño normal, con relación VD/VI < 1. Placas ateromatosas calcificadas de vasos coronarios. Árbol traqueo-bronquial principal permeable. No se identifica imágenes de condensación. Tenue opacidad con atenuación en vidrio esmerilado en el segmento basal medial del lóbulo inferior derecho, inespecífico. No se identifica nódulos mayores de 4 mm. Opacidades lineales que retraen parcialmente el parénquima en ambos ápices, de aspecto secuelar. Leve enfisema centrolobulillar. Engrosamiento pleural asociado a algunas placas calcificadas en ambos lóbulos superiores. No se observan linfonodos mediastínicos aumentados de tamaño. Pequeña hernia hiatal. Esqueleto torácico sin lesiones traumáticas ni infiltrativas evidentes. Quiste cortical renal derecho simple de 10 mm.
Impresión: Ateromatosis aórtica y de vasos coronarios. Enfisema pulmonar leve a moderado. Engrosamiento pleural focal calcificado superior bilateral, en contexto secuelar. Quiste renal derecho simple.